Informe de TC de tórax

Hallazgos:
No se observa el nódulo descrito en los exámenes de junio y marzo del 2010, en el segmento anterior del lóbulo superior. Bronquiectasias en el segmento medial del lóbulo medio Tenues imágenes de enfisema pulmonar centrolobulillar en ambos lóbulos superiores. Superficies pleurales normales. Grandes vasos de configuración y calibre conservado. Corazón de tamaño normal. Calcificaciones parietales aórticas No se observan linfonodos hiliares o mediastínicos aumentados de tamaño. Glándulas suprarrenales normales. Quiste renal izquierdo y quistes hepáticos.

Impresión diagnóstica:
No se observan nódulos pulmonares Bronquiectasias en el segmento medial del lóbulo medio Leve enfisema pulmonar.